TOMOGRAFÍA COMPUTADA DE TÓRAX
HALLAZGOS: Adecuado contraste de la arteria pulmonar y sus ramas, no se identifica defectos de llene sugerentes de trombos. Tronco arterial pulmonar de calibre normal. Corazón de tamaño conservado, con adecuada relación entre las cámaras. No se observa derrame pericárdico. Aorta de calibre conservado, con algunas placas de ateroma calcificadas. Linfonodos mediastínicos paratraqueales superiores e inferiores derechos y subcarinales levemente aumentados de tamaño hasta 12 mm. Pequeña hernia hiatal por deslizamiento. No se observa derrame pleural. Vía aérea principal permeable, con algunas secreciones en los bronquios principales. Enfermedad pulmonar difusa caracterizada por vidrio esmerilado y opacidades reticulares periféricas, de predominio basal, con bronquiectasias y bronquiolectasias por tracción, sin panalización. El vidrio esmerilado en las bases tiene distribución peribroncovascular y parcheada. No se observa focos de condensación ni nódulos pulmonares sospechosos. Esqueleto torácico sin lesiones de tipo infiltrativo.
IMPRESIÓN: Sin evidencias de tromboembolismo pulmonar. Enfermedad pulmonar difusa fibrosante, con patrón indeterminado. El vidrio esmerilado puede corresponder a fibrosis o traducir exacerbación. Ateromatosis aórtica. Pequeña hernia hiatal.